Descripción de hallazgos:
Se administró contraste por vía periférica en extremidad superior derecha, el cual refluye ampliamente hacia la vena yugular derecha, y a una extensa red de colaterales en la pared torácica, intercostales, y perivertebrales, hacia la vena cava superior a través de la ácigos. Catéter supraclavicular derecho con extremo distal en la vena cava superior. Se aprecia estenosis del tronco braquiocefálico venoso derecho, el calibre se recupera a nivel de la confluencia, y la vena cava superior es de calibre normal permeable. Tronco venoso izquierdo, venas subclavia y yugular izquierda de buen calibre. Signos de una fístula arteriovenosa permeable en el antebrazo izquierdo, gran desarrollo de colaterales del sistema venoso superficial de extremidad superior y pared torácica izquierdas. Arco torácica de calibre y trayecto normal, con algunas placas de ateroma hipodensas que no determinan estenosis significativa. Placa calcificada en el arco aórtico. En el origen de la arteria subclavia izquierda , antes del nacimiento de la arteria vertebral, se identifica una placa de ateroma no calcificada, que determina una estenosis aproximada de 70%. No se observan defectos de llene en el árbol arterial pulmonar compatibles con trombos. Tronco de la arteria pulmonar de 28 mm de diámetro. Cámaras cardiacas de tamaño conservado, con relación VD/VI < 1. Calcificación de arterias coronarias. No se observan linfonodos mediastínicos aumentados de tamaño. Superficies pleurales y pericardio sin alteraciones. Árbol traqueo-bronquial principal permeable, de paredes engrosadas, con áreas de impactación mucosa en los lóbulos inferiores. Atelectasias subsegmentarias basales de los lóbulos inferiores. Esqueleto torácico sin lesiones traumáticas ni infiltrativas evidentes. Signos de daño renal crónico bilateral.

Impresión:
Significativa estenosis del tronco venoso braquiocefálico derecho, la que se encuentran flanqueada por el catéter venoso central. Extensa red de colaterales hacia la vena cava superior. Estenosis significativa de la arteria subclavia izquierda proximal. Ateromatosis aorto-coronaria. Atelectasias sub segmentarias bibasales.